TC de tórax

Hallazgos:
Árbol tráqueo bronquial principal permeable. Engrosamiento peribronquial de predominio lóbulo inferiores. Extensos focos de condensación que compromete completamente el lóbulo inferior derecho, y en menor medida en segmento apical y posterior del lóbulo superior derecho y línea segmento superior y basal posterior del lóbulo inferior izquierdo. Bronquiectasias en lóbulo medio y língula con impactaciones mucosa, sin cambios significativos. Bandas parenquimatosas densas en ambos ápices pulmonares y lóbulo medio de aspecto cicatricial, sin cambios. Aumento de tamaño del nódulo sólido alargado en el segmento apical del lóbulo superior derecho, que actualmente mide 12 mm versus 8 mm en el previo (imagen 84). Enfisema centrolobulillar y paraseptal, sin cambios. Leve derrame pleural derecho. Adenopatía hiliar derecha 8 mm, aspecto reactivo. Adenopatía aortopulmonar y paratraqueal inferior derecha de 10 mm. Corazón de tamaño normal. No se observa derrame pericárdico. Grandes vasos mediastínicos de calibre y trayecto habituales. Ateromatosis aórtica marginal. Aneurisma sacular del cayado aórtico de 8 mm, sin cambios. No se observan lesiones óseas infiltrativas. Reservorio de quimioterapia pectoral derecho con extremo distal de catéter en vena cava superior. Trombosis venosa crónica de la vena yugular interna derecha.

Impresión diagnóstica:
Extensa neumonía del lóbulo inferior derecho con menor compromiso del lóbulo inferior izquierdo y lóbulo superior derecho. Leve derrame pleural derecho y adenopatía mediastínicas e hiliar derecha, de aspecto reactivo. Aumento de tamaño de nódulo pulmonar derecho. Bronquiectasias asociado a impactaciones mucosas en língula y lóbulo medio, sin cambios significativos. Enfisema pulmonar leve, sin cambios. Aneurisma sacular del cayado aórtico sin cambios respecto a estudio previo.